TC DE TÓRAX
HALLAZGOS: Árbol tráqueo-bronquial principal permeable. Grandes vasos mediastínicos de trayecto y calibre normal. Pulmones bien insuflados, sin imágenes de condensación ni nódulos. Nódulo de 3mm en el segmento anteromedial del lóbulo inferior izquierdo. Al comparar con TC del 2011 no presenta cambios. No se observa derrame pleural. No se observa linfonodos mediastínicos aumentados de tamaño. Corazón aumentado de tamaño. Ateromatosis cálcica aórtica
IMPRESIÓN: Nódulo pequeño pulmonar izquierdo de naturaleza indeterminada, sin cambios.